TC DE TÓRAX
HALLAZGOS: Tráquea y bronquios principales permeables. Pulmones parcialmente insuflados, atelectasia cicatricial parcial asociada a bronquiectasias por tracción del segmento inferior de língula de aspecto residual. Superficies pleurales normales, sin derrame pleural. Granuloma calcificado en lóbulo superior izquierdo. Corazón aumentado de tamaño, discreto aumento de tamaño del VI, estructuras vasculares mediastínicas de calibre y trayecto normal, moderada calcificación de la aorta.
IMPRESIÓN: Atelectasia cicatricial parcial del lóbulo superior izquierdo, donde además se observa un granuloma calcificado. Ateromatosis aórtica. Leve cardiomegalia.